Tomografía computada de tórax

Descripción de hallazgos:
Árbol tráqueo bronquial permeables. Pulmones sin imágenes de condensación. Nódulo calcificado en lóbulo superior izquierdo. Nódulo en vidrio esmerilado puro de 5 mm segmento ápico posterior del lóbulo superior izquierdo (Imagen 45). Opacidades lineales, aumento de la densidad en vidrio esmerilado y engrosamiento septal, en segmento anterior del lóbulo superior derecho y basales de ambos lóbulos inferiores, probablemente residuales. Superficies pleurales y pericardio sin alteraciones. Corazón de tamaño normal. Grandes vasos del mediastino de trayecto y calibres normales. Calcificaciones parietales en la válvula aórtica, aorta ascendente-descendente, vasos supra aórticos y arterias coronarias derechas e izquierda y sus ramas descendente anterior y circunfleja. Stent en arteria DA. No se observan linfonodos mediastínicos aumentados de tamaño. Foco de enostosis en vértebra L2. Imagen de litiasis pielocaliciaria derecha de 4 mm e izquierda de 2,5 mm.

Impresión diagnóstica:
Nódulo subsolido en LSI indeterminado, que se sugiere controlar. Opacidades parenquimatosas en LSD y lóbulos inferiores, probablemente residuales a un proceso inflamatorio infeccioso. Ateromatosis cálcica de Aorta, arterias coronarias y vasos supraorticos. Litiasis renal bilateral.